TC de tórax
Hallazgos: Examen limitado por artefacto de movimiento e insuficiente opacificación de la arteria pulmonar y sus ramas. En estas condiciones no se observan defectos de llene en el árbol arterial pulmonar compatibles con trombos. Tronco de la arteria pulmonar de 31 mm de diámetro. Resto de los grandes vasos mediastínicos de trayecto y calibre normal Leve dilatación de cámaras cardíacas derechas, con relación VD/VI > 1. No identifico adenopatías mediastínicas. Vía aérea central permeable. En el parénquima pulmonar se identifica extenso vidrio esmerilado en todo los lóbulos pulmonares asociado foco de condensación de predominio en lóbulos inferiores, con distribución periférica y peribroncovascular. No identifico nódulos sospechosos. Sin derrame pleural significativo ni neumotórax. Esqueleto torácico sin lesiones de aspecto agresivo. Fractura por aplastamiento del cuerpo vertebral de T8 de aspecto no reciente. Hernia hiatal. En los segmentos visibles de abdomen también se identifica una masa parcialmente evaluable de 86 mm intraperitoneal, anterior al riñón izquierdo. ¿Bazo accesorio?
Impresión: Examen limitado técnicamente, estas condiciones no identifico evidencias de tromboembolismo pulmonar. Neumonía multifocal con patrón altamente sugerentes de COVID-19. Leve dilatación de cámaras cardíacas derechas. Masa intraperitoneal izquierda, podría corresponder a un Bazo accesorio.